Informe de TC de tórax

Descripción de hallazgos:
Árbol traqueo-bronquial principal permeable. Pulmones hipoinsuflados, con cuatro focos de condensación bilaterales cavitados, ubicados en los segmentos posterior y anterior de LSD y anterior y apicoposterior del lóbulo superior izquierdo. Áreas de vidrio esmerilado y engrosamiento septal interlobulillar subpleural en lóbulos inferiores y en segmento anterior de LSI. Atelectasias segmentarias posteriores de ambas bases. Derrame pleural bilateral leve, mayor a izquierda. No se observa derrame pericárdico. Grandes vasos mediastínicos de calibre y trayecto normales. Corazón de tamaño normal. Conglomerado de adenopatías paratraqueal inferior izquierdo de 16 mm de diámetro. Espondilosis dorsal incipiente. No se observan lesiones óseas traumáticas ni destructivas. Catéter venoso yugular derecho con extremo distal ubicado en vena cava superior.

Impresión diagnóstica:
Neumonia necrotizante multifocal bilateral. Derrame pleural bilateral leve mayor a izquierda. Atelectasias en las bases pulmonares. Adenopatías mediastínicas izquierdas.